TC de tórax
Hallazgos: Árbol traqueo bronquial principal permeable. Estructuras vasculares mediastínicas sin alteraciones. No se observan linfonodos mediastínicos aumentados de tamaño. Pequeño nódulo periférico de 2.5 mm de diámetro en el segmento medial del lóbulo medio. Nódulo de 3 mm de diámetro, periférico, en el segmento anterior del lóbulo superior derecho. Nódulo de 3.3 mm de diámetro en el segmento basal lateral del lóbulo inferior izquierdo. Tenue opacidad focal mal definida, con atenuación en vidrio esmerilado en el lóbulo medio, cercano a la cisura, de aproximadamente 4 mm de diámetro. Las estructuras vasculares mediastínicas no presentan alteraciones. Cámaras cardíacas de tamaño normal. No se observa derrame pericárdico. No se observa derrame pleural. Finas bandas atelectásicas en el segmento lingular inferior.